TC DE TÓRAX
DESCRIPCIÓN DE HALLAZGOS: Atelectasias bibasales subsegmentarias de mayor magnitud a derecha. Foco de condensación del segmento lateral del lóbulo medio. No se observan otras imágenes de condensación ni nódulos mayores de 6 mm. Enfisema centrololbulillar. Superficies pleurales y pericardio sin alteraciones. Corazón de tamaño normal. Grandes vasos mediastínicos de trayecto y calibre normales. No se observan linfonodos mediastínicos aumentados de tamaño. Cambios degenerativos de la columna dorsal.
IMPRESIÓN: Foco de condensación del segmento lateral del lóbulo medio.